Informe de TC de tórax
Descripción de hallazgos: Artefacto por movimiento. Vía aérea central permeable. Pulmones adecuadamente insuflados, se observa densidad en vidrio esmerilado difuso, de leve predominio perihiliar y hacia los ápices asociado a engrosamiento septal interlobulillar bilateral, simétrico y regular y del intersticio axial. Atelectasia del lóbulo inferior izquierdo. No se observan nódulos mayores de 4 mm. Leve derrame pericardico. Leve derrame pleural bilateral. Cardiomegalia con predominio de cavidades derechas. Dilatación de tronco arteria pulmonar, que mide hasta 38 mm de diámetro, y de sus principales ramas, con ramas perifericas de menor calibre. Ateromatosis aortocoronaria. Adenopatías mediastínicas de hasta 15 mm, parcialmente viosualizadas en este estudio no contrastado ubicadas a nivel prevascular, en ventana aortopulmonar, subaorticas, paratraqueales derechas. Hilios de difícil evaluación dado gran dilatación vascular, en este estudio no contrastado.
Impresión: Los hallazgos descritos en parénquima pulmonar pueden estar en contexto de edema pulmonar agudo asociado a cardiomegalia, leve derrame pleural, pericárdico y engrosamiento intersticial. Se puede considerar dentro de los diagnósticos diferenciales una hemorragia alveolar difusa Signos de hipertensión pulmonar, se sugiere complementar con TC torax con contraste. Atelectasia del lóbulo inferior izquierdo. Ateromatosis aortocoronaria. Adenopatías mediastínicas.